TOMOGRAFÍA COMPUTADA DE TÓRAX

Antecedentes clínicos de tumor de colon en estudio. Hallazgos. Tráquea y bronquios de calibre normal, permeables. No se identifican áreas de condensación. Nódulo en vidrio esmerilado de 10 mm segmento apical del lóbulo superior derecho (imagen 60). Nodulillos centrolobulillares y algunos tapones bronquiales subsegmentarios en lóbulos superiores. Tenues densidades centrolobulillares en vidrio esmerilado periféricas en los lóbulos inferiores. No hay evidencias de derrame pleural. Corazón de tamaño normal. Calcificación en arterias coronarias. Arteria pulmonar y aorta de calibre conservado. Ateromatosis parcialmente calcificada aórtica y de troncos supraaórticos. No se identifica adenopatías en mediastino. No se identifica lesiones óseas destructivas. Secuelas de fracturas costales derechas. Nódulos tiroideos hipodensos bilaterales.

IMPRESIÓN:
Examen sin evidencias de diseminación al tórax por su enfermedad de base. Nódulo en vidrio esmerilado del lóbulo superior derecho, indeterminado. Se sugiere controlar en 6-12 meses. Tenues opacidades en esmerilado subpleurales bibasales, inespecíficas. Ateromatosis aortocoronaria y de troncos supraaórticos. Pequeños nódulos tiroideos